TC DE TÓRAX
DESCRIPCIÓN DE HALLAZGOS: Vía aérea principal permeable. No se observa focos de condensación. Tres nódulos pulmonares de 8 mm en los segmentos anterior del lóbulo superior derecho y basal lateral del lóbulo inferior izquierdo. Algunas opacidades nodulares subpleurales bilaterales. Escasas bronquiolectasias por tracción bibasales, mayor a derecha, asociadas a tenue retículo. No se observa panalización. Tenues opacidades en vidrio esmerilado bilaterales difusas. No se observa derrame pleural. Tronco de la arteria pulmonar mide 31 mm. Restantes vasos mediastínicos de calibre normal, con calcificaciones parietales aórticas en troncos supraaórticos. Corazón de tamaño conservado. Calcificaciones en el plano valvular aórtico. Leve cantidad de líquido pericárdico. Linfonodos mediastínicos menores de 10 mm. Dilatación esofágica, posiblemente en relación con diagnóstico de referencia. Esqueleto torácico sin lesiones destructivas. Mínimo neumoperitoneo (correlacionar con antecedentes quirúrgicos).
IMPRESIÓN: Mínimos elementos de fibrosis pulmonar, posiblemente en contexto de enfermedad de base. Vidrio esmerilado bilateral difuso, inespecífico. Aumento de calibre del tronco de la arteria pulmonar que sugiere hipertensión pulmonar. Nódulos pulmonares bilaterales de naturaleza indeterminada.